TC de tórax
Hallazgos: Examen técnicamente adecuado, con buena opacificación de la arteria pulmonar y sus ramas. No se observan defectos de llene en el árbol arterial pulmonar compatibles con trombos. Tronco de la arteria pulmonar de 29 mm de diámetro. Relación VD/VI < 1. Ambos valores en rango normal. Grandes vasos mediastínicos sin alteraciones. Corazón de tamaño normal. Linfonodos mediastínicos de tamaño conservado. Superficies pleurales y pericardio sin alteraciones. Árbol traqueo-bronquial principal permeable. Pulmones adecuadamente insuflados, sin imágenes de condensación. Pequeños focos de densidad en vidrio esmerilado en el LSI. Atelectasia subsegmentaria en el LII. Esqueleto torácico sin alteraciones significativas. Líquido libre peritoneal perihepático. Signos de esplenectomía.
Impresión diagnóstica: Examen sin evidencias de tromboembolismo pulmonar. Pequeños focos de densidad en vidrio esmerilado en el LSI, inespecíficos. Líquido libre peritoneal perihepático.